TC de tórax

Hallazgos:
Arteria pulmonar y sus ramas lobares y segmentarias permeables, de calibre y trayecto conservados, sin imágenes intraluminales sugerentes de trombos. Aorta de trayecto y calibre normales. Corazon de tamano normal, relacion VD/VI menor de 1. No se observan linfonodos mediastinicos aumentados de tamaño. Tráquea y bronquios principales permeables. Condensación del lóbulo medio y segmento basal posterior derecho, asociado a leve derrame pleural ipsilateral.

Impresión:
Examen sin signos actuales de tromboembolismo pulmonar. Condensación de lóbulo medio y segmento basal posterior derecho, compatible con neumonia, asociado a leve derrame pleural.